Hallazgos:
Árbol tráqueo-bronquial principal permeable. Grandes vasos mediastínicos de trayecto y calibre normal. Imágenes de aspecto secuelar en ambos vértices pulmonares. Atelectasia pasiva bibasal. Leve enfisema centrolobulillar en segmento apical del lóbulo superior derecho. Leve derrame pleural bilateral. No se observa linfonodos mediastínicos aumentados de tamaño. Corazón de tamaño normal. Leve derrame pericárdico.

Impresión:
Leve derrame pleural bilateral asociado a atelectasias bibasales. Leve derrame pericárdico. Leve enfisema a derecha.